TC DE TÓRAX

DESCRIPCIÓN DE HALLAZGOS:
Vía aérea principal permeable. Vidrio esmerilado parcheado, de distribución bilateral y periférica a con discreto predominio basal, asociado a pequeño foco de retículo intralobulillar en el lóbulo superior derecho y algunas bronquiolectasias por tracción. No se observa panal. No se observa imágenes de condensación ni nódulos sospechosos. Pequeño nódulo calcificado de 5 mm (imagen 201) en el segmento basal anteromedial del LII, benigno. No se observa derrame pleural ni pericárdico. Dilatación del tronco de la arteria pulmonar de hasta 33 mm. Resto de vasos mediastínicos permeables, de trayecto y calibre normales. Corazón de tamaño aumentado, a expensas de las cámaras derechas, que determina una rectificación del septo interventricular. Ateromatosis de vasos coronarios. La pared lateral del VD mide 3 mm. No se observan linfonodos mediastínicos aumentados de tamaño. Adenopatías axilares bilaterales de hasta 14 mm. No identifica lesiones óseas traumáticas ni destructivas. Ascenso de la unión esofagogástrica hacia el tórax a través de una hernia hiatal de aproximadamente 25 mm.

IMPRESIÓN:
Enfermedad pulmonar intersticial difusa con predominio de vidrio esmerilado, lo que sugiere un diagnóstico alternativo a UIP. Considerar compromiso pulmonar en contexto de mesenquimopatía. Signos de hipertensión pulmonar. Ateromatosis aortocoronaria. Adenopatías axilares bilaterales. Hernia hiatal.